TC DE TÓRAX
HALLAZGOS: Examen técnicamente adecuado, con buena opacificación de la arteria pulmonar y sus ramas. Se detectan defecto de llene central de la arteria segmentaria para el segmento anterior del lóbulo superior derecho y otro defecto de llene central de la arteria para segmento anterior del lóbulo superior izquierdo, ambos compatibles con trombos. No se observan otros defectos de llene en el árbol arterial pulmonar compatibles con trombos de forma categórica. No se identifica hallazgos sugerentes de sobrecarga ventricular derecha, cámaras cardiacas de tamaño conservado, con relación VD/VI < 1. Grandes vasos mediastínicos sin alteraciones. Tronco de la arteria pulmonar de 22 mm de diámetro. Arcada ateromatosis mixta aórtica, de vasos supraaórticos y de arterias coronarias. No se observan linfonodos mediastínicos aumentados de tamaño. No se reconoce derrame pleural ni pericárdico. Árbol traqueo-bronquial principal permeable. Pulmones adecuadamente insuflados, sin imágenes de condensación ni nódulos pulmonares mayores 5 mm de diámetro. Opacidades reticulares subpleurales en ambas bases pulmonares de predominio a izquierda, asociados a tenues opacidades de línea media lado. La que puede ser secundaria a efecto gravitacional. Esqueleto torácico sin lesiones traumáticas ni destructivas.
IMPRESIÓN DIAGNÓSTICA: Dos defectos de llene sugerentes de trombos en ambas arterias segmentarias para los segmentos pulmonares anteriores de los lóbulos pulmonares superiores izquierdo y derecho. No se observan hallazgos sugerentes sobrecarga ventricular derecha. Ateromatosis mixta aórtica, de vasos supraaórticos y de arterias coronarias.